TC de tórax

Hallazgos:
Reservorio quimioterapia en región pectoral derecha, con extremo distal del catéter en vena cava superior. Árbol traqueobronquial principal permeable. Parénquima pulmonar sin imágenes de condensación. Estabilidad del nódulo en el segmento basal lateral izquierdo (Imagen 219), mide 3 mm. No se identifica el nodulo del LID. No se evidencian otros nódulos pulmonares mayores a 3 mm. Han aparecido densidades reticulares intralobulilares bilaterales de distribución preferentemente cortical, sin gradiente en el eje craneo caudal, con escasos elementos de fibrosis (bronquiolectasias por tracción). Superficie pericárdica sin alteraciones relevantes. No se observan linfonodos mediastínicos ni hiliares mayores de 10 mm. El resto del estudio no evidencia nuevos hallazgos significativos que consignar.

Impresión:
Enfermedad pulmonar difusa con escasos elementos de fibrosis, posiblemente manifestación de toxicidad a drogas. Estabilidad del nódulo pulmonar del LII.